Informe de TC de tórax

Hallazgos:
Arbol traqueobronquial permeable. Grandes vasos mediastínicos de calibre y trayecto normal. No se observan focos de condensación ni derrame pleural. Los nódulos pulmonares en control han disminuido de tamaño. No han aparecido nuevas lesiones. No se observan adenopatías mediastínicas Corazón de tamaño normal. No se observan lesiones óseas toráxicas destructivas.

Impresión:
Disminución de tamaño de los nódulos pulmonares en control.